TC de tórax

Descripción de hallazgos:
Tráquea y bronquios principales permeables. Lesión tumoral central del lóbulo superior derecho, que mide aproximadamente 4.5 cm., determinado oclusión del bronquio lobar con atelectasia completa de este lóbulo, invasión mediastínica que determina estenosis filiforme de la vena cava superior, además de obstrucción de la arteria pulmonar para el lóbulo superior derecho. La masa descrita se continúa con un engrosamiento con densidad de partes blandas de aspecto infiltrativo que compromete el hilio pulmonar derecho, mediastino paratraqueal, existiendo adenopatías confluentes en el mediastino subaórtico, e hilio pulmonar izquierdo. Adenopatía para-esofágica baja izquierda. Numerosos nódulos pulmonares de formas irregulares, la mayoría espiculados y algunos cavitados distribuidos en ambos campos. No observa derrame pleural ni derrame pericárdico. Significativa elevación del hemidiafragma derecho. Presencia de colaterales venosas por la pared torácica hacia el sistema hemi-ácigos. La aorta presenta calibre conservado. Lesiones óseas escleróticas nodulares múltiples en costillas, cuerpos vertebrales, clavícula derecha sugerentes de implante secundario. Significativa elevación del hemidiafragma derecho.

Impresión:
Neoplasia broncogénica diseminada, con implantes nodales, mediastínicos pulmonares bilaterales y óseos, determina estenosis filiforme de la vena cava superior y parálisis diafragmática derecha.